TC DE TÓRAX

HALLAZGOS:
Árbol traqueo-bronquial principal permeable. No se observa focos de condensación. Nódulo subsólido de 3 mm en el segmento apicoposterior del lóbulo superior izquierdo (imagen 88), inespecífico. No se aprecia derrame pleural. Corazón de tamaño normal. No se observa derrame pericárdico. Grandes vasos mediastínicos de trayecto y calibre normales. No se observa linfonodos mediastínicos aumentados de tamaño. Esqueleto torácico sin evidencia de lesiones destructivas. Pequeña lesión focal hipodensa hepática en el segmento IV b, puede corresponder a quiste.

IMPRESIÓN DIAGNÓSTICA:
Sin evidencia de diseminación torácica.